Informe de TC de tórax
Descripción de hallazgos: Árbol tráqueo-bronquial principal permeable. Grandes vasos mediastínicos de trayecto y calibre normal. Insuflación pulmonar adecuada. No se identifica nódulos pulmonares No se observa derrame pleural. No se observa linfonodos mediastínicos aumentados de tamaño. Corazón de tamaño normal.
Impresión diagnóstica: Examen sin hallazgos patológicos.